Informe de TC de tórax
Hallazgos: Arbol tráqueo bronquial principal permeable. Condensación periférica y atelectasia en língula, lóbulo medio y en ambos segmentos basales posteriores. Leve derrame pleural bilateral. Nódulos pulmonares y opacidades nodulares bilaterales de distribución peribronquial sin cambios con respecto a examen previo, de leve mayor tamaño que en estudio anterior. Superficies pericárdicas y pleurales sin alteraciones. Grandes vasos mediastínicos de trayecto y calibre conservado. Catéter venoso izquierdo con extremo distal en vena cava superior. No hay signos de trombosis. Linfonodos mediastínicos de tamaño normal. Silueta cardíaca de tamaño normal. Cambios degenerativos en cuerpos vertebrales.
Impresión: Condensación y atelectasia en lóbulos inferiores, lóbulo medio y língula. Derrame pleural bilateral de leve cuantía. Nódulos y opacidades nodulares pulmonares bilaterales de naturaleza indeterminada de leve mayor tamaño que en estudio previo.